TC de tórax
Hallazgos: Tráquea y bronquios principales permeables. Grandes vasos mediastínicos de trayecto y calibre normales . Tronco arteria pulmonar mide 27 mm. Parénquima pulmonar reemplazado por incontables lesiones nodulares bilaterales de distribución al azar compatibles con metástasis. En este contexto no se visualizan imágenes de condensación No se observa derrame pleural ni pericárdico. Corazón de tamaño normal. No se observan linfonodos mediastínicos aumentados de tamaño. Tiroides de tamaño conservado. Esqueleto torácico sin lesiones.
Impresión: Extenso compromiso metastásico pulmonar bilateral.